Tomografía computada de tórax
Hallazgos: Se logra adecuado contraste a nivel de arteria pulmonar y ramas segmentarias. No se observan defectos de llene sugerentes de trombos. Arteria pulmonar a nivel de la bifurcación de calibre normal, mide 28mm. Cámaras cardiacas de tamaño normal, sin desviación de septo y con relación VD/VI menor a 1. Gran cifosis dorsal, lo que produce un desplazamiento anterior de la Traquea en su porcion superior. Árbol tráqueo-bronquial principal permeable. Grandes vasos mediastínicos de trayecto y calibre normal. Arco Áortico y Aorta descendente con calcificaciones parietales. En ambos campos pulmonares superiores y medios se observan imágenes focales, periféricas y centrales en vidrio esmerilado. Condensación en ambos lóbulos inferiores, mayor a izquierda y en la língula con broncograma aéreo. Derrame pleural bilateral leve a moderado. No se observa linfonodos mediastínicos ni hiliares aumentados de tamaño.
Impresión diagnóstica: Examen negativo para tromboembolismo pulmonar. Condenación pulmonar bilateral mayor a izquierda asociada a derrame pleural bilateral de probable etiologia infecciosa. Cifosis dorsal.